TC DE TÓRAX
DESCRIPCIÓN DE HALLAZGOS: Árbol traqueo-bronquial principal permeable. Imágenes de aspecto secuelar en el lóbulo superior izquierdo asociado a bronquiectasias de predominio en língula, con algunas calcificaciones parenquimatosas. Nódulos centrolobulillares en vidrio esmerilado y árbol en brote, con predominio en segmentos superiores y bibasales posteriores de ambos lóbulos inferiores. Vidrio esmerilado con distribución en mosaico, que se acentúa en espiración. Superficies pleurales y pericardio sin alteraciones. Corazón de tamaño normal. Grandes vasos mediastínicos de trayecto y calibre conservado. Escasa calcificaciones parietales aórticas. Linfonodos mediastínicos de tamaño conservado, con escasas calcificaciones en linfonodos subcarinal y paratraqueal derecho. No se observan lesiones óseas traumáticas ni destructivas. Entesofito de L2.
IMPRESIÓN: Enfermedad de la vía aérea caracterizada por bronquiectasias y compromiso de la vía aerea periférica (nódulos centrolobulillares y patron de atenuación en mosaico). iSecuelas parenquimatosas pulmonares de TBC. Ateromatosis aórtica.